Tomografía computada de tórax
Hallazgos: Árbol traqueo-bronquial principal permeable. Discreto aumento de grosor de las paredes bronquiales. En el lobulo superior derecho se observa algunas densidades centrolobulillares agrupadas en su segmento posterior. Leve enfisema centrolobulillar y paraseptal. Nodulos poligonales y lenticulares paracisurales de hasta 7 mm en el LM y LII, con aspecto de linfonodos intrapulmonares (imagen 85,87, 70). Nódulo sólido de 3 mm en el segmento anterior del LSI (im 68). Nódulo sólido de 4 mm en el segmento lingular inferior (im 94). Superficies pleurales y pericardio sin alteraciones. Corazón de tamaño normal. Calcificaciones coronarias. Aorta y arteria pulmonar de calibre normal. Placas parcialmente calcificadas en aorta y vasos supra-aorticos. No se observa adenopatías mediastínicas ni hiliares. Cálculos vesiculares. Quistes renales bilaterales.
Impresión diagnóstica: Nódulos pulmonares bilaterales, la mayoría de aspecto benigno (linfonodos), dos de ellos izquierdos, de naturaleza indeterminada. Densidades centrolobulillares agrupadas en el lóbulo superior derecho, posiblemente de naturaleza inflamatoria/infecciosa Ateromatosis cálcica aorto-coronaria y de vasos supra-aorticos.